Descripción de hallazgos:
Árbol traqueo-bronquial principal permeable. Engrosamientos pleurales apicales bilaterales. Pulmones sin imágenes de condensación ni nódulos sospechosos. Pequeños nódulos no mayores de 4 mm. Superficies pleurales sin alteraciones. Corazón de tamaño normal. Derrame pericárdico que se distribuye principalmente hacía la región inferior, sin signos de tabicación ni engrosamiento visible de las hojas pericárdicas. Grandes vasos mediastínicos de trayecto y calibre normales. No se observan linfonodos mediastínicos aumentados de tamaño. Esqueleto torácico sin lesiones traumáticas ni infiltrativas. HALLAZGOS: Leve derrame pericárdico inespecífico.